INFORME DE TC DE TÓRAX
DESCRIPCIÓN DE HALLAZGOS: Árbol tráqueo-bronquial principal permeable. Dilatación del tronco de la arteria pulmonar y de ramas arteriasles intrapulmonares Placas calcificadas en las paredes aorticas. Calcificaciones gruesas en el plano de la válvula aórtica y válvula mitral.Pulmón derecho disminuido de volumen e izquierdo bien insuflado. No se observan sombras de condensación. Bulas subpleurales apicales izquierdas aisladas, una de ellas en relación a nódulo de 0,9 cm de diámetro, de contorno irregular y bordes bien definidos, sin calcificación en su interior. Derrame pleural derecho de gran cuant{ia, asociado a atelectasia pasiva del lóbulo inferior ipsilateral. Derrame pleural laminar izquierdo. Discreto aumento de grosor del intersticio axial central y focos aislados de engrosamiento intersticial subpleural bilateral. Nodulo mediastínico prevascular de 1,7cm de diámetro. Corazón globalmente aumentado de tamaño. Calcificaciones en arterias coronarias.
IMPRESIÓN DIAGNÓSTICA: Derrame pleural derecho de gran cuantía Valvulopatia aórtica y probablemente mitral. Ateromatosis calcica aortica y coronaria. Signos de hipertensión pulmonar. Nódulo pulmonar apical izquierdo de aspecto indeterminado. Compromiso pulmonar intersticial, compatible con diagnostico clinico de ICC. Nódulo mediastínico anterior ¿timoma?